TC de tórax

Hallazgos:
Se logra adecuado contraste a nivel de arteria pulmonar y ramas segmentarias. No se observan defectos de llene sugerentes de trombos. Arteria pulmonar a nivel de la bifurcación tiene un diámetro de 30 mm. Cámaras cardiacas de tamaño normal, sin desviación de septo y con relación VD/VI menor a 1. Árbol tráqueo-bronquial principal permeable. Grandes vasos mediastínicos de trayecto y calibre normal. Imágenes de condensación multifocales de predominio en ambos lóbulos superiores y lóbulo medio. Atelectasia de los segmentos posteriores de ambos lóbulos inferiores. Derrame pleural laminar a derecha. Neumotórax leve a derecha con tubo de drenaje en la cavidad pleural. Persisten adenopatías mediastínicas superiores, para-aórticas, en ventana aortopulmonar periesofágicas, infracarinales e hiliares bilaterales simétricas, de similares características a control anterior. Las adenopatías paratraqueales derechas impresionan de mayor tamaño, con centro hipodenso en su interior, compatibles con antecedente de biopsia.

Impresión:
Examen sin evidencias de tromboembolismo pulmonar. Focos de condensación multiples bilaterales. Neumotorax leve a derecha. Derrame pleural laminar a derecha. Adenopatías mediastínicas e hiliares bilaterales.